Tomografía computada de tórax
Hallazgos: Aorta torácica de calibre y trayecto conservados en todos sus segmentos. Medidas de la aorta Segmento Medida (mm) Anillo valvular aórtico 25 x26 mm Porción sinusal 30 x 30 x 31mm Unión sino-tubular 27 x 27mm Aorta ascendente proximal 30 x 31 mm Aorta ascendente distal 31 x 31 mm Arco aórtico transverso 29 x 29 mm Arco aórtico distal 30 x 30 mm Istmo 30 x 31mm Aorta descendente 25 x 26 mm Aorta infradiafragmática 25 x 25 mm Aorta a la altura del tronco celíaco 25 x 26 mm Aorta a la altura de la arteria mesentérica superior 22 x 23mm Aorta a la altura de las arterias renales 22x 23 mm Aorta infrarrenal 19 x 22 mm Tronco de la arteria pulmonar de 24 mm de diámetro. Corazón de tamaño normal. Engrosamiento y calcificaciones en la válvula aórtica. No se observan adenopatías mediastínicas. Superficies pleurales y pericardio sin alteraciones. Árbol traqueo-bronquial principal permeable. Ateromatosis calcificada aórtica y en el origen de la arteria subclavia derecha No se identifican imágenes de condensación ni nódulos pulmonares sospechosos. En el lóbulo tiroídeo izquierdo se observa un nódulo con relace heterogéneo y una gruesa calcificación en su espesor, que mide aproximadamente 28 x 32 mm. Esqueleto torácico sin lesiones óseas destructivas. Cambios degenerativos de los discos intervertebrales dorsales multisegmentarios.
Impresión: Ateromatosis calcificada aórtica y en la arteria subclavia derecha. Valvulopatía aórtica. Nódulo tiroídeo izquierdo que se sugiere caracterizar con ecografía.